Descripción de hallazgos: Árbol tráqueo bronquial principal permeable. No se observa imágenes de condensación. Bandas atelectásicas bi basales y en el lóbulo medio, asociado a tenues opacidades lineales, las cuales estén en probable contexto de hipoinsuflación. No se observan nódulos sospechosos. Nódulo calcificado en el lóbulo superior derecho de 4 mm, de aspecto benigno. Corazón de tamaño normal. No se observa derrame pericárdico. Grandes vasos mediastínicos de trayecto y calibre normales. Ateromatosis cálcica de arterias coronarias. Linfonodos mediastínicos de tamaño. Linfonodos calcificados hiliares derecho y paratraqueales derecho. No se observa derrame pleural. Catéter venoso central derecho con extremo distal en vena cava superior. Bocio difuso con nódulos calcificados a derecha.
Impresión: Banda atelectásicas basales y en el LSD. Nódulos pulmonares menor de 3 mm, de aspecto indeterminado. Ateromatosis calcificada coronaria. Bocio nodular.